TC de tórax

Antecedentes: Control TOT. Neumonia COVID y/o focos aspiración (emesis pre-IOT). Hallazgos Árbol traqueo bronquial permeable con escasas secreciones proximales y en el trayecto del tubo traqueal, cuyo extremo distal se encuentra a 20 mm de la carina. Oclusión por secreciones del bronquio para el lóbulo inferior derecho, con extensión a bronquios segmentarios. Grandes focos de condensación y atelectasia en lóbulos inferiores de predominio en zonas posteriores. No se observan nódulos sospechosos. Pequeño quiste aéreo de pared fina en el segmento apicoposterior de lóbulo superior izquierdo, inespecífico. Superficies pleurales y pericárdica sin alteraciones. Corazón de tamaño normal. Calcificaciones coronarias. Grandes vasos mediastínicos de calibres y trayectos conservados. Adenopatía paratraqueal derecha inferior de 11 mm de diámetro menor. Espondilosis dorsal. No se observan lesiones óseas destructivas.

Impresión:
Neumonía de lóbulos inferiores, en el lóbulo inferior derecho con obstrucción bronquial por secreciones, considerar aspiración. Pequeña adenopatia mediastínica derecha. Ateromatosis coronaria.